TC DE TÓRAX
HALLAZGOS: Tráquea y bronquios permeables. Tubo de traqueostomía bien posicionado. Comparar con estudio previo, ha regresado, casi completamente el derrame izquierdo y hay un drenaje in situ. Leve derrame pleural derecho y atelectasia en segmento posterior del lóbulo inferior. Grandes vasos y corazón sin variaciones. El ascenso del colon retroesternal se observa sin realce y con poca representacion de la pared posterior en su tercio medio, sin embargo no hay colecciones adyacentes no gas extraluminal. El resto de la pared es de realce normal. El área de anastomosis superior se observa de características conservadas. Leve neumotórax derecho.
IMPRESIÓN: Ascenso de colon con pérdida de definición de la pared posterior del asa ascendida en tercio medio sin evidentes signos de perforación. Se sugiere control. Disminución significativa del derrame pleural bilateral. Atelectasia pasiva en el lóbulo inferior derecho. Leve neumotórax derecho.